TOMOGRAFÍA COMPUTADA DE TÓRAX
DESCRIPCIÓN DE HALLAZGOS: Cambios actínicos en el lóbulo superior derecho y segmento superior del lóbulo inferior de este mismo lado. Los pequeños nódulos pulmonares observados en estudio anterior no presentan cambios. No se observan focos de condensación. No se observa derrame pleural. Grandes vasos de trayecto y calibre conservado. Arterio-esclerosis aórtica y de arterias coronarias. Corazón de tamaño normal. Leve cantidad de líquido pericárdico, sin cambios al comparar con estudio anterior. No se observan linfonodos hiliares o mediastínicos aumentados de tamaño.
IMPRESIÓN DIAGNÓSTICA: Pequeños nódulos pulmonares sin cambios al comparar con estudio anterior. Secuelas actínicas derechas.